Hallazgos: Vía área principal permeable. Leve engrosamiento de las paredes bronquiales. No se observa condensación. Nódulo lingular mide 5 mm (imagen 195). Nódulo de 4 mm en el segmento anterior de lóbulo superior izquierdo (imagen 159) Nódulo sólido en segmento basal lateral de lóbulo inferior izquierdo, mide 9 mm. (imagen 267). Enfisema paraseptal y centro-lobulillar moderado. Derrame pleural bilateral leve mayor a derecha, con atelectasias pasivas de lóbulos inferiores. Corazón de tamaño normal. Pericardio sin alteraciones. Aorta torácica y tronco de la arteria pulmonar de calibre conservado. Placas de ateroma calcificadas parietales aórticas y en arterias coronarias. Placas de ateroma aórticas parcialmente calcificadas, de arterias coronarias y carótida común izquierda. Adenopatías paravertebrales, periesofágicas y retrocrurales bilaterales de hasta 18 mm. No se observa lesiones traumáticas ni infiltrativas evidentes.
Impresión: Nódulos pulmonares izquierdos de naturaleza indeterminada. Derrame pleural bilateral de mayor cuantía a derecha. Adenopatías mediastínicas. Enfisema pulmonar. Ateromatosis calcificada aortocoronaria.